INFORME DE TC DE TÓRAX
HALLAZGOS: Árbol tráqueo bronquial principal permeable. Grandes vasos mediastínicos de calibre y trayecto normales. Aorta ascendente mide 25mm, al igual que su porción descendente. El tronco de la arteria pulmonar mide 30 mm. Pequeñas calcificaciones en pared de arco aórtico. Pulmones adecuadamente insuflados sin imágenes condensación. Nódulo pulmonar sólido de 16 mm, en segmento basal anterior del LID, de leve menor tamaño que en estudio previo. (previamente de 17 mm). Nódulo de 5 mm. en segmento apical de LSD, y otro de 4mm en segmento basal anteromedial del LII, sin variaciones. El resto de los nódulos sin variaciones significativas. No se observan nuevos nódulos. No se observa derrame pleural ni neumotórax. No se observa linfonodos mediastínicos aumentados de tamaño. Corazón de tamaño normal. No se observa derrame pericárdico. Nódulo tiroideo a nivel del istmo, con calcificaciones gruesas, sin variaciones significativas.
IMPRESIÓN DIAGNÓSTICA: Control de cáncer de recto con signos de compromiso pulmonar secundario, sin variaciones significativas respecto de estudio anterior. Nódulo tiroideo istmico. Ateromatosis aórtica.